Tomografía computada de tórax

Hallazgos:
Se comprueba la presencia de lesiones fibro-retráctiles en ambos lóbulos superiores, mayores a derecha donde se observa bronquiectasias quísticas y varicosas y algunas cavidades aéreas. En este lóbulo se observa también algunos nódulos calcificados compatibles con granulomas. No se observa imagen sugerente de micetoma. La imagen visible en la radiografía corresponde a sobreproyección de estas bronquiectasias quísticas con uno de estos granulomas. La opacidad focal en el vértice del hemitórax izquierdo descrito en radiografía simple corresponde a tejido adiposo extrapleural traccionado. Importante distorsión y desplazamiento de las estructuras bronquiales hiliares por las secuelas fibro-retráctiles de los lóbulos superiores. En el segmento basal medial del lóbulo inferior derecho se observa algunas imágenes de bronquiolitos, con atelectasia de este segmento y discreta dilatación y distorsión de las estructuras bronquiales. Se observa además un patrón de atenuación en mosaico en ambos pulmonares particularmente evidente en los lóbulos inferiores el que probablemente guarda relación con compromiso obstructivo de la vía aérea pequeña. Dilatación del tronco de la arteria pulmonar (3,2 cm). Placa de engrosamiento pleural en el tercio superior y medio del hemitórax izquierdo. Bandas de aspecto cicatricial en lóbulo medio y língula en los cuales se observan además disminuidos de volumen.

Impresión:
bronquiectasias y granulomas calcificados. Signos sugerentes de compromiso de la via aerea pequeña (bronquiolitis constrictiva). Dilatación de la arteria pulmonar, lo que puede traducir hipertensión pulmonar.